Hallazgos: Con respecto al estudio previo persiste una imagen de masa infiltrativa mal delimitada de la pared torácica anterior, que en el presente control tiene espesor de aproximadamente 19 mm. El engrosamiento pleural que compromete el seno costofrénico anterior derecho, también se observa de menor espesor, pues tiene un espesor de 12 mm. El engrosamiento a nivel del seno costofrénico posterior ha disminuido de espesor alcanzando 9 mm. No observo nuevos engrosamientos pleurales. Ha disminuido el derrame pleural derecho, persisten signos de Pleurodesis caracterizado por material hiperdenso parietal. La tráquea y los bronquios principales se encuentran permeables, no se demostró masas ni nódulos pulmonares. No observo compromiso óseo. Corazón y vasos del mediastino de calibre y trayecto normal.
Impresión: Control de mesotelioma, que muestra menor volumen de las lesiones pleurales y de la pared torácica derecha.